TC de tórax
Hallazgos: Reservorio de quimioterapia en hemitórax anterior derecho, con extremo distal de catéter en vena cava superior. Tráquea y bronquios principales permeables. Secreciones en el lumen de la tráquea. Grandes vasos del mediastino de calibre y trayecto conservados. Calcificaciones parietales en aorta y origen de los troncos supraaórticos. Leve dilatación de arterias bronquiales que nacen desde la aorta descendente proximal hasta 2,8 mm. No se observan focos de condensación. Persisten las opacidades nodulares irregulares, en segmento apicoposterior de LSI, que determinan retracción pleuroparenquimatosa y leve dilatación bronquiolar, sin cambios respecto a previo. La de mayor tamaño, que mide 19 mm y presenta calcificaciones puntiformes. En el segmento apical del lóbulo superior derecho persiste la opacidad nodular peribroncovascular periférica no calcificada de 15 mm, sin cambios. Otras pequeñas opacidades nodulares menores de 3 mm en relación a la vía aérea distal bilaterales, algunas calcificadas. Moderado enfisema pulmonar de predominio centrolobulillar, sin cambios significativos. No se observa derrame pleural. Corazón de tamaño normal, leve cantidad de líquido pericárdico. No se observan linfonodos mediastínicos aumentados de tamaño. Esqueleto torácico sin lesiones óseas traumáticas o destructivas.
Impresión: Examen sin evidencia de compromiso secundario pulmonar. Opacidades nodulares de lóbulos superiores, sin cambios. Enfisema pulmonar moderado. Ateromatosis aórtica. Leve derrame pericárdico, menor que en examen previo.